Descripción de hallazgos: Árbol traqueo-bronquial principal permeable. No se observa imágenes de condensación. Persistencia de los nódulos pulmonares sólidos bilaterales que se controla, los cuales presentan disminución de tamaño. Comparando con los nódulos objetivado previamente, el del segmento anteromedial del lóbulo inferior izquierdo mide 11 mm (imagen 255; previo 13 mm) y el nódulo subpleural del lóbulo superior derecho mide 9 mm (imagen 151; previo 12 mm). También se observa reducción de tamaño del nódulo de 11 mm adyacente a la cisura mayor del lóbulo inferior derecho (imagen 213, previo 16 mm). El nódulo cavitado de 15 mm del segmento del segmento lingular superior se observa similar tamaño (imagen 145)), demostrando disminución del componente sólido excéntrico. No han aparecido nuevos nódulos pulmonares sospechosos. En estudio actual ya no se observa el defecto de llene en el origen de las arterias pulmonares segmentarias basal lateral y posterior derechas. Pericardio sin alteraciones. No se observa derrame pleural. Corazón de tamaño normal. Grandes vasos mediastínicos de trayecto y calibre normales. No se observa linfonodos mediastínicos aumentados de tamaño. Esqueleto torácico sin lesiones traumáticas ni infiltrativas. Reservorio de quimioterapia en región pectoral derecha con catéter con extremo distal en vena cava superior. Vía venosa izquierda en vena cava superior. Resto del estudio sin cambios relevantes que consignar
Impresión: Disminución de tamaño de los nódulos pulmonares sólidos bilaterales que se controlan. No han aparecido nuevos nódulos pulmonares sospechosos. Signos de repermeabilización de las ramas de la arteria pulmonar para los segmentos basales derechos.